HALLAZGOS: Vía aérea principal permeable. No se observa imágenes de condensación. Tres nódulos pulmonares en el lóbulo inferior izquierdo, el mayor de 6 mm de diámetro en el segmento basal posterior del lóbulo inferior derecho. Nodulo poligonal de 4 mm de diámetro en el lóbulo superior derecho, con aspecto de linfonodo intrapulmonar. No se observa derrame pleural ni neumotórax. Grandes vasos mediastínicos de trayecto y calibre normales. Corazón de tamaño normal. Linfonodos mediastínicos e hiliares de tamaño normal. Esófago torácico sin alteraciones. Tiroides levemente aumentada de tamaño, con algunos nódulos hipodensos de hasta 7 mm bilaterales.
IMPRESIÓN: Pequeños nódulos pulmonares bilaterales de naturaleza indeterminada. Nódulos tiroídeos.